TC DE TÓRAX

DESCRIPCIÓN DE HALLAZGOS:
Examen técnicamente adecuado, con buena opacificación de la arteria pulmonar y sus ramas. No se observan defectos de llene en el árbol arterial pulmonar compatibles con trombos. Tronco de la arteria pulmonar de 23 mm de diámetro. Cámaras cardíacas de tamaño conservado, con relación VD/VI < 1. Restantes vasos mediastínicos sin alteraciones, como variante anatómica la arteria carótida común izquierda se origina del tronco braquiocefálico izquierdo y presenta una placa ateromatosa dicho tronco. No se observan linfonodos mediastínicos aumentados de tamaño. Superficies pleurales y pericardio sin alteraciones. Árbol traqueo-bronquial principal permeable. Pulmones sin imágenes de condensación ni nódulos mayores de 3 mm. Tenue bronquiolectasia en segmento lateral del lóbulo medio. Foco de enfisema aislado a nivel de la língula. Bandas atelectásicas en lóbulos inferiores, língula y lóbulo medio. Esqueleto torácico sin lesiones destructivas. Aumento de tamaño de la glándula tiroides.

IMPRESIÓN:
Examen sin evidencias de tromboembolismo pulmonar.